Hallazgos: Árbol tráqueo-bronquial principal permeable. Bronquio para el segmento apical del lóbulo superior derecho emerge del bronquio principal derecho independiente del bronquio lobar superior, como variante anatómica. Han desaparecido las aéreas opacidades nodulares de los lóbulos superiores, descritas en el examen previo, no se observan condensaciones pulmonares. Enfisema centrolobulillar y paraseptal moderado, de predominio centrolubulillar y en los lóbulos superiores, con una bula apical derecha de 13 mm, sin cambios respecto a estudio previo. Material de sutura y cambios cicatriciales pleuroparenquimatosos en la base pulmonar izquierda. Pericardio sin alteraciones. No se observa derrame pleural, engrosamiento pleural en la base pulmonar izquierda, probablemente cambios post-quirúrgicos. Corazón de tamaño normal. Grandes vasos mediastínicos de trayecto y calibre normal. Ateromatosis calcificada aórtico-coronaria y de grandes vasos mediastínicos. No se observa linfonodos mayores a 10 mm de diámetro. Espondilosis dorsal, no se observan lesiones óseas infiltrativas ni traumáticas.
Impresión: Resolución de las opacidades nodulares en lóbulos superiores. Moderado enfisema centrolobulillar y paraseptal pulmonar. Ateromatosis aórtica y coronaria.